Informe de TC de tórax

Descripción de hallazgos:
Examen técnicamente adecuado, con buena opacificación de la arteria pulmonar y sus ramas. No se observan defectos de llene en el árbol arterial pulmonar compatible con trombos. El tronco de la arteria pulmonar mide 23 mm de diámetro. Las cámaras cardíacas son de tamaño conservado, con una relación VD - VI menor a 1. Aorta de calibre normal. Como variante anatómica se observa el origen directo en el cayado aórtico de la arteria vertebral izquierda. No se observan linfonodos mediastínicos aumentados de tamaño. Focos de engrosamiento pleural en lóbulos superiores, el mayor de 4 mm de espesor a derecha. No se observa derrame pleural. Árbol traqueo bronquial principal permeable. Parénquima pulmonar sin imágenes de condensación ni nódulos mayores a 4 mm. Esqueleto torácico sin lesiones destructivas. Foco de enostosis en cuerpo vertebral de T7.

Impresión diagnóstica:
Examen sin evidencia de tromboembolismo pulmonar. Pequeños focos de engrosamiento pleural bilaterales.